Informe de TC de tórax

Hallazgos:
Vía aérea principal permeable. No se observa focos de condensación. Bandas parenquimatosas retráctiles en el segmento basal posterior del lóbulo inferior izquierdo. Pequeños nódulos pulmonares bilaterales de 3 mm (imágenes 71, 153, 170). No se observa derrame pleural. Superficie pleural sin alteraciones. Grandes vasos mediastínicos permeables y de calibre conservado. Mínimas calcificaciones en el origen de la arteria subclavia izquierda. Corazón de tamaño normal. Calcificaciones en arterias coronarias. No se observa derrame pericárdico. No se observa adenopatías. Compromiso osteoblástico difuso del esqueleto torácico, no se observa fracturas.

Impresión:
Compromiso osteoblástico difuso, de aspecto secundario. Pequeños nódulos pulmonares bilaterales de naturaleza indeterminada. Ateromatosis coronaria.